TC de tórax
Hallazgos: Tráquea y bronquios principales permeables. Pulmones poco insuflados, opacidad hipo ventilatoria basal bilateral. No observo imagen de consolidación. Atelectasia pasiva compresiva posterior y basal en ambos campos pulmonares, en relación a leve derrame bilateral, de distribución homogénea. Calcificación severa del arco aórtico y moderada de segmento descendente aorta torácica. Corazón aumentado tamaño, prótesis biológica en posición aórtica. Calcificación coronaria moderada. Marcapasos en pared torácica superior izquierda, electrodo en la orejuela y la región apical del VD. Linfonodos mediastínicos paratraqueales y subcarinales, de hasta 10 mm no confluentes. Acuñamiento anterior de vértebras dorsales bajas.
Impresión: Derrame pleural bilateral de leve cuantía. Atelectasia parcial de lóbulos inferiores. Ateromatosis cálcica aórtica y coronaria. Cardiomegalia.